TOMOGRAFÍA COMPUTADA DE TÓRAX
DESCRIPCIÓN DE HALLAZGOS: Buena opacificación de la arteria pulmonar y sus ramas. Defectos de llene lineales en la rama arterial para el segmento basal posterior del lóbulo inferior derecho y en rama segmentaria basal anteromedial del LII, esta última disminuida de calibre. Tronco de la arteria pulmonar de 28 mm de diámetro. Arterias bronquiales de calibre conservado. Cámaras cardiacas de tamaño conservado, con relación VD/VI < 1. Vía aérea principal permeable. No se observa focos de condensación. Nódulo subpleural en el lóbulo inferior derecho, estable. Bandas parenquimatosas periféricas en ambos lóbulos inferiores, sin cambios significativos. No se observa derrame pleural ni pericárdico. Grandes vasos mediastínicos de calibre y trayecto conservado. Ateromatosis calcificada en el arco aórtico. Linfonodos hiliares y mediastínicos de tamaño normal. No se reconoce lesiones óseas de carácter agresivo.
IMPRESIÓN: Tromboembolismo pulmonar en rama arterial de ramas segmentarias, sin signos de sobrecarga ventricular. Las características de los defectos, la disminución de calibre de una de las ramas y la presencia de lesiones cicatriciales pulmonares bilaterales sugiere cronicidad. Ateromatosis calcificada aórtica.